Informe de TC de tórax
Descripción de hallazgos: Vía aérea principal permeable. Escasas secreciones traqueales. Nódulo sólido de 7 mm, con un volumen de 0,123 mL, en el segmento basal lateral del lóbulo inferior izquierdo (Serie1, Imagen 235), que no ha variado desde diciembre de 2019. Dos pequeños nódulos sólidos subpleurales de 3 mm del segmento superior polo inferior izquierda y anterior del lóbulo superior derecho, pueden corresponder a linfonodos (156 y 153). No se observan focos de condensación ni derrame pleural. Corazón de tamaño normal. No se observa derrame pericárdico. Grandes vasos mediastínicos de calibre y trayecto normal. No se observa linfonodos aumentados de tamaño. Esqueleto torácico sin lesiones traumáticas ni destructivas. Tiroides aumentada de tamaño, presenta un nódulo hipodenso en el lóbulo derecho. Pequeña hernia hiatal por deslizamiento.
Impresión: Nódulo pulmonar del lóbulo inferior izquierdo, indeterminado. Bocio y nódulo tiroideo derecho. Pequeña hernia hiatal.